Informe de TC de tórax
Hallazgos: Árbol traqueo-bronquial principal permeable. Áreas parcheadas difusas de vidrio esmerilado de predominio periférico y basal, algunas de ellas condensantes, mayor hacia las bases. Atelectasias subsegmentaria en ambos lóbulos inferiores. Nódulo de 3 mm en el segmento lateral del lóbulo medio. No se identifican nódulos sospechosos. Superficies pleurales y pericardio sin alteraciones. Corazón de tamaño normal. Grandes vasos mediastínicos de trayecto y calibre normales. No se observan linfonodos mediastínicos aumentados de tamaño. Esqueleto torácico sin lesiones de aspecto agresivo. En las porciones visibles del abdomen se identifica disminución difusa de la densidad hepática.
Impresión diagnóstica: Hallazgos altamente sugerentes de neumonía COVID 19. Nódulo en el segmento lateral del lóbulo medio, indeterminado. Esteatosis hepática.